Informe de TC de tórax

Descripción de hallazgos:
Árbol tráqueo-bronquial principal permeable. Focos de condensación bibasales, mayor a izquierda. Opacidad mal delimitada de 19 mm en el LSD con broncograma aéreo. Áreas mal definidas en vidrio esmerilado de predominio peribronquiales con predominio a derecha y en lóbulos superiores. Derrame pleural bilateral, mayor a derecha con componente cisural. No se observa linfonodos mediastínicos aumentados de tamaño. Aorta de diámetro normal con placas de ateroma calcificadas periféricas. Tronco pulmonar prominente mide 36 mm en este estudio sin contraste. Cardiomegalia asociada a calcificación de arterias coronarias y de la válvulas, de predominio en tricúspide.

Impresión:
Areas mal delimitadas en vidrio esmerilado bilaterales asociada a opacidad nodular en LSD que pueden tener un origen inflamatorio-infeccioso o biien congestivo dado por edema, se sugiere controlar. Derrame pleural bilateral, mayor a derecha con focos de condensación atelectásico bibasales. Cardiomegalia asociada a calcificaciones vasculares. Tronco pulmonar prominente.